Tomografía computada de tórax

Descripción de hallazgos:
Examen técnicamente adecuado, con buena opacificación de la arteria pulmonar y sus ramas. No se observan defectos de llene en el árbol arterial pulmonar compatibles con trombos. Tronco de la arteria pulmonar de 30 mm de diámetro. Cámaras cardiacas de tamaño conservado, con relación VD/VI < 1. El tronco de la arteria pulmonar mide 30 mm. No se identifican hematomas intramurales, disección ni ulceras penetrantes en aorta torácica. Huso aórtico. Plegamiento del tercio distal de la aorta torácica, probablemente secundario a marcada cifosis. Placas de ateroma calcificadas en aorta torácica y arterias coronarias. No se observan linfonodos mediastínicos aumentados de tamaño. Superficies pleurales y pericardio sin alteraciones. Árbol traqueo-bronquial principal permeable. No se observa condensación ni nódulos pulmonares. Fractura por aplastamiento de los cuerpos vertebrales de D6, D7, D8, D9 y D12 y de las plataformas vertebrales superiores de L2 y L3, con colapso completo del cuerpo vertebral de D6 y D12. Moderada dilatación de la vía biliar intra y extrahepática, el colédoco mide 12 mm, sin un factor obstructivo evidente.

Impresión diagnóstica:
Examen sin evidencias de tromboembolismo pulmonar. Fractura por aplastamiento de los cuerpos vertebrales de D6, D7, D8, D9 y D12 y de las plataformas vertebrales superiores de L2 y L3. Ateroesclerosis aortocoronaria. Huso aórtico. Moderada dilatación de la vía biliar, sin un factor obstructivo evidente.